Tomografía computada de tórax

Hallazgos:
Árbol tráqueo-bronquial principal permeable. Pulmones bien insuflados, sin imágenes de condensación. Pequeños nódulos pulmonares, el mayor de ellos subpleural basal posterior derecho de 7 mm (Im 144). Nódulo subsólido en el LID (imagen 86) Grandes vasos mediastínicos de trayecto y calibre normal. Aterosclerosis aórtica y coronaria. No se observa linfonodos mediastínicos aumentados de tamaño. No se observa derrame pleural. Corazón de tamaño normal.

Impresión:
Pequeños nódulos sólidos pulmonares de naturaleza indeterminada. Nódulo subsólido en el LID. Se sugiere controlar.